TOMOGRAFÍA COMPUTADA DE TÓRAX
DESCRIPCIÓN DE HALLAZGOS: Se logra adecuado contraste a nivel de arteria pulmonar y ramas segmentarias. No se observan defectos de llene sugerentes de trombos. Tronco de la arteria pulmonar de calibre normal, mide 25 mm de diámetro a nivel de la bifurcación. Cámaras cardiacas de tamaño normal, sin desviación de septo y con relación VD/VI menor a 1. Grandes vasos mediastínicos de trayecto y calibre normal. Superficie pleural y pericardio sin alteraciones. No se observa derrame pleural. Árbol tráqueo-bronquial principal permeable. No se observan imágenes de condensación ni nódulos sospechosos. Nódulo calcificado de 3 mm en el segmento apical del lóbulo superior derecho, benigno. No se observa linfonodos mediastínicos aumentados de tamaño.
IMPRESIÓN: Examen sin evidencias para tromboembolismo pulmonar.